TC de tórax
Hallazgos: Vía aérea principal permeable. No se observa focos de condensación ni nódulos pulmonares sospechosos. Superficie pleural lisa, sin derrame. Grandes vasos mediastínicos permeables y de calibre normal. Pequeños nódulos hipodensos tiroideos bilaterales. Corazón de tamaño normal. Extensas calcificaciones en arterias coronarias. No se observa derrame pericárdico. Linfonodos mediastínicos e hiliares de tamaño normal. Pequeño linfonodo retrocrural derecho de 6 mm, inespecífico. Cambios postquirúrgicos en la unión gastroesofágica, con leve ascenso del fondo gástrico al tórax. Sin lesiones óseas de carácter destructivo.